Informe de TC de tórax
Descripción de hallazgos: Árbol traqueo bronquial principal permeable. Parénquima pulmonar sin imágenes de condensacion no nódulos mayor a 3 mm. Corazón de tamaño normal. No se observa derrame pericárdico. Grandes vasos mediastínicos son de trayecto y calibre normales. Ateromatosis calcificada de las ramas supraaórticas. No se observan linfonodos mediastínicos aumentados de tamaño. No se observa derrame pleural. Esqueleto torácio se evidencia lesión destructiva. Cateter venoso central, con extremo distal en en vena cava superior.
Impresión: Examen sin evidencias de diseminación intratorácica de primario conocido.